TC de tórax
Hallazgos: Traqueo-bronquial principal permeable con algunas secreciones traqueobronquiales. Engrosamiento pleural nodular concéntrico y masa de mayor tamaño que en estudio previo, que mide hasta 84 mm (antes 72 mm) la cual comprime venas pulmonares, con trayecto filiforme de vena pulmonar superior izquierda y oblitera los bronquios hacia la língula y segmentos basales, con atelectasia casi total del lóbulo inferior izquierdo. Infiltración del pericardio en su aspecto lateral izquierdo y de la grasa pericardica. Signos de invasión de la pared torácica en su aspecto lateral e inferior, más evidente que en el estudio previo Progresión significativa del patrón micronodular del pulmón derecho asociado a engrosamiento septal nodular. han aumentado las imágenes quísticas derechas. Leve neumotórax derecho. No se observa derrame pleural. Corazón de tamaño normal. No se observa linfonodos mediastínicos aumentados de tamaño. Múltiples lesiones escleróticas del esqueleto visible, sin cambios.
Impresión: Masa neoplásica infiltrativa con invasión mediastínica, extenso compromiso pleural metastásico, invasión del pericardico y de pared torácica con signos de progresión al comparar con estudio anterior. Linfangitis carcinomatosa derecha más destacada que en el estudio previo. Leve neumotórax derecho. Lesiones óseas sin cambios significativos.